Informe de TC de tórax

Hallazgos:
Vía aérea principal permeable. Foco condensación que compromete la región central del lóbulo superior izquierdo, con extensión a la língula, asociado algunas áreas parcheadas de vidrio esmerilado y nódulos centrolobulillares hacia distal y aislados en el segmento superior del LII. No se observa derrame pleural. Grandes vasos mediastínicos permeables. Corazón de tamaño normal, no se observa derrame pericárdico. Adenopatías paraaórticas, subaórticas e hiliares izquierdas de hasta 10 mm. Sin lesiones óseas de carácter agresivo.

Impresión diagnóstica:
Condensación del lóbulo superior izquierdo. Adenopatías mediastínicas e hiliares izquierdas.